Informe de TC de tórax

Hallazgos:
Vía aérea principal permeable. Secreciones traqueales. No se observa focos de condensación ni nódulos sospechosos. Pequeño quiste pulmonar de 4 mm en segmento posterior del lóbulo superior derecho, inespecífico. Atelectasias bibasales, mayores a derecha. No se observa neumotórax ni derrame pleural. Grandes vasos mediastínicos permeables y de calibre conservado. Corazón de tamaño normal. No se observa derrame pericárdico. Linfonodos mediastínicos de tamaño normal. Fracturas no desplazadas del segundo y quinto arcos costales anteriores derechos y del tercero al sexto arco costales anteriores izquierdos. Leve aumento de volumen y densidad de las partes blandas anteriores de la región cervical inferior.

Impresión diagnóstica:
Atelectasias bibasales. Fracturas costales bilaterales, según lo descrito, no desplazadas.